Tomografía computada de tórax
Hallazgos: Moderado hidroneumotórax derecho tabicado. Catéter de drenaje pleural basal derecho. Condenación y disminución del lóbulo inferior derecho asociado al derrame. Traquea y bronquios permeables. Secreciones traqueales. En el hemitórax izquierdo no se observan focos de condensación. En el territorio vascular pulmonar se observa un defecto de llene en arteria para los segmentos basal lateral y antero-medial del lóbulo inferior izquierdo que se extiende a segmento basal lateral, compatible con trombo. El tronco de la arteria pulmonar es de calibre normal. Corazón de tamaño normal. la relación ventrículo derecho- ventrículo izquierdo es menor de 1. Leve derrame pericárdico. Ateroesclerosis aórtica y de arterias coronarias. No se observan linfonodos mediastínicos aumentados de tamaño.
Impresión diagnóstica: Mesotelioma. Hidroneumotórax derecho tabicado. Tromboembolismo pulmonar segmentario sin signos de sobrecarga derecha. Derrame pericárdico.